Hallazgos: Vía aérea principal permeable. Vidrio esmerilado en todos los lóbulos pulmonares, algunos de morfología redondeada y de mayor extensión en lóbulo superior izquierdo donde se encuentra asociado engrosamiento septal liso. Escasos focos de condensación en segmentos basales de ambos lóbulos inferiores, a derecha de predominio peribroncovascular asociado a retracción del parénquima pulmonar y dilatación bronquial. No se identifica derrame pleural ni neumotórax. Corazón de tamaño normal, sin derrame pericárdico. Extensas calcificaciones del plano valvular aórtico y mitral. Tronco arteria pulmonar de 28 mm. Resto de los grandes vasos mediastínicos de trayecto y calibre normales. Ateromatosis calcificada en aorta, vasos supraaórticos y arterias coronarias. No se observan adenopatías mediastínicas. Esqueleto torácico sin lesiones de aspecto agresivo. Imágenes hipodensas de aspecto quístico renales izquierdas de hasta 34 mm.
Impresión: Neumonía multifocal con patrón altamente sugerente de COVID-19. Calcificaciones del plano valvular aórtico y mitral. Ateromatosis aórtica, de vasos supraaórticos y arterias coronarias.